Tomografía computada de tórax
Descripción de hallazgos: Vía aérea central permeable. Engrosamiento bronquial difuso. Escasas opacidades en vidrio esmerilado centrolobulillares de predominio en lóbulos superiores y leve enfisema paraseptal. No identifico focos de condensación ni nódulos sospechosos. Superficies pleurales sin alteraciones. Extensas calcificaciones en vasos coronarios. Corazón de tamaño normal. Pericardio fino, sin derrame ni adherencias fijas a la pared anterior del tórax. La distancia desde el borde posterior del esternón a la pared VD es de 27 mm. Aorta torácica de calibre normal en todos sus segmentos, con leve calcificación parietal en aorta torácica ascendente y en el arco. Troncos supraaórticos de origen convencional, con calcificaciones en origen de arteria subclavia izquierda y del tronco arterioso braquiocefálico. Tronco de la arteria pulmonar de 29 mm. No identifico adenopatías mediastínicas ni axilares. No aprecio lesiones óseas de aspecto agresivo. Imágenes redondeadas corticales renales derechas, de hasta 85 mm la de mayor tamaño, impresionan de aspecto quístico. Una más pequeña de 45 mm con su pared densa que podría ser nodular o parcialmente calcificado.
Impresión diagnóstica: Enfermedad ateromatosa de vasos coronarios. Ateromatosis aórtica y supra aórtica, con leve calcificación en segmento ascendente. Leve enfisema paraseptal y escasas opacidades nodulares centrolobulillares, posiblemente en contexto de hábito tabáquico. .